TC DE TÓRAX
HALLAZGOS: Vía aérea central permeable. No se observa focos de condensación ni nódulos sospechosos. Atelectasias subsegmentarias en segmentos inferior de la língula, medial y lateral del lóbulo medio y finas bandas atelectásicas de ambos lóbulos inferiores. No se observa derrame pleural. Mínima cantidad líquido pericárdico. Corazón de tamaño normal. Grandes vasos mediastínicos de calibre normales. Drenaje venoso anómalo del lóbulo superior derecho a la vena cava superior. No se observa linfonodos mediastínicos, axilares ni hiliares mayores de 10 mm. Pequeños linfonodos en espacio prevascular de hasta 7 mm y retrocrural derecho de 5 mm. No se identifican lesiones óseas traumáticas ni infiltrativas en el esqueleto torácico.
IMPRESIÓN DIAGNÓSTICA: Estudio torácico sin evidencia diseminación metastásica. Drenaje venoso anómalo del lóbulo superior derecho.